Hallazgos:
Tráquea y bronquios fuentes permeables. Grandes vasos mediastínicos de calibre y trayecto conservado. Pulmones adecuadamente insuflados. Persiste masa de 5,1 x 2,5 x 3,6 cm en el segmento ápico-posterior del lóbulo superior izquierdo, sin cambios significativos respecto a examen previo. Los nódulos pulmonares observados en el lóbulo superior derecho, lóbulo medio y lóbulo superior izquierdo no han presentado variaciones en su tamaño, a excepción de un nódulo subpleural de 12 mm en el segmento apical del LSD con leve crecimiento respecto a control previo. No han aparecido nuevos nódulos pulmonares. En ambos lóbulos inferiores se observan densidades reticulares intralobulillares, asociado a opacidades en vidrio esmerilado y bronquiolectasias y bronquiectasias por tracción. No se observa derrame pleural ni neumotórax. Corazón de tamaño conservado. Catéter de quimioterapia en vena cava superior. Se mantienen lesión lítica del cuerpo vertebral de T6 y lesión blástica a nivel de la escápula derecha, sin variaciones significativas respecto a estudio previo.

Impresión:
Control de Ca de colon etapa IV, con implante pulmonar secundario, sin cambios significativos en relación a examen previo. Nódulos pulmonares bilaterales, la mayoría estables en tamaño. Lesiones óseas sin cambios. Enfermedad pulmonar difusa con elementos de fibrosis, sin cambios respecto a control previo.